Informe de TC de tórax

Descripción de hallazgos:
Árbol tráqueo-bronquial principal permeable. Grandes vasos mediastínicos de trayecto y calibre normal. Pulmones bien insuflados, sin imágenes de condensación. Mínimo enfisema pulmonar, no hay signos de enfermedad insterticial pulmonar. Se observan tres nódulos calcificados de hasta 3mm ubicados en segmento apicoposterior izquierdo, segmento basomedial derecho y segmento basal anterior derecho. No se observa derrame pleural, ni pericardico. No se observa linfonodos mediastínicos aumentados de tamaño. Cardiomegalia. Marcapasos ubicado en región pectoral derecha, con electrodos ubicados a nivel del AD y VD. En forma incidental se identifican múltiples cálculos en vesícula biliar, algunos de ellos calcificados.

Impresión:
Nódulos pulmonares de carácter más probable benigno. Cardiomegalia. Colelitiasis.